Tomografía computada de tórax
Hallazgos: Tráquea y bronquios principales permeables. Tubo endotraqueal bien situado. Disminución de tamaño y extensión de los focos de condensación multilobares, especialmente en el lóbulo superior izquierdo, persistiendo los mayores en el lóbulo superior derecho, segmento superior del lóbulo inferior derecho y en la periferia de los lóbulos inferiores. No se identifica derrame pleural ni pericárdico. Corazón de tamaño normal. Grandes vasos mediastínicos permeables y de calibre conservado. Catéter central izquierdo con extremo distal en vena subclavia izquierda, el diámetro de este vaso es similar al del catéter y hay algunas colaterales venosas cervicales bajas. Ateromatosis parcialmente calcificada aórtica. Adenopatías retrotraqueal, paratraqueales superiores e inferiores y subcarinales y prevasculares han disminuido de tamaño, la mayor paratraqueal inferior derecha midiendo 13 mm. Sonda enteral avanzada hacia estómago. No se observan lesiones óseas traumáticas ni destructivas.
Impresión diagnóstica: Neumonía multifocal, con disminución del tamaño de los focos de condensación. Disminución del tamaño de las adenopatías mediastínicas. Ateromatosis aórtica.